Tomografía computada de tórax
Hallazgos: Adecuado contraste de la arteria pulmonar y sus ramas. No se observa defectos de llene sugerentes de trombos. Tronco de la arteria pulmonar de calibre normal. Corazón de tamaño normal, no se observa derrame pericárdico. Linfonodos mediastínicos normales. No se observa derrame pleural. Leve aumento de tamaño del lóbulo tiroideo derecho, con un nódulo espontáneamente hiperdenso de 7 mm. Vía aérea principal permeable. No se observa focos de condensación ni nódulos pulmonares de carácter sospechoso. Esqueleto torácico sin lesiones.
Impresión: Sin evidencias de tromboembolismo pulmonar. Nódulo tiroideo derecho.